Informe de TC de tórax

Hallazgos:
Arbol traqueobronquial principal permeable. Persisten múltiples nódulos sólidos en vidrio esmerilado bilaterales de similar distribución e igual tamaño. No se han agregado nuevos nódulos ni otras alteraciones del parénquima. En el mediastino persisten adenopatías no calcificadas paratraqueales inferiores y linfonodos calcificados en el hilio derecho-subcarinal. Aorta de calibre normal, con calcificación del arco. Arteria pulmonar permeable y de calibre normal. Corazón de tamaño normal. No hay derrame pleural ni pericárdico. No hay otros cambios significativos respecto del examen previo.

Impresión:
Control de múltiples nódulos pulmonares y adenopatías mediastínicas que no han variado respecto al control previo de hace 1 mes.